Informe de TC de tórax
Hallazgos: Sonda de alimentación enteral avanzada hacia la cavidad abdominal. Clips quirúrgicos en relación al aspecto anterolateral izquierda de la pared esofágica a nivel del tercio distal del esófago, observando además algunas burbujas de gas que impresionan extraluminales y aumento de densidad partes blandas adyacentes. Esófago con contenido líquido aéreo, de leve mayor calibre hacia proximal de los cambios postquirúrgicos. Árbol traqueo-bronquial principal permeable, con engrosamiento parietal, más significativo hacia el lóbulo inferior izquierdo. Pequeño divertículo traqueal del aspecto posterolateral derecho. Algunas secreciones traqueales e impactación mucosa distal. Imágenes de ocupación bronquial de los segmentos basales posterior y medial del lóbulo inferior izquierdo. Bronquios dilatados, más evidentes en lóbulo inferior derecho No identifico focos de condensación ni nódulos sospechosos. Hacia la língula se observan tenues opacidades en vidrio esmerilado, engrosamiento de los septos y bronquial y algunas bronquiolectasias. También observan tenues áreas de opacidad en vidrio esmerilado mal definidas en el segmento apical del lóbulo superior derecho. Opacidades reticulares periféricas bilaterales, inespecíficas. Moderado enfisema centroacinar y paraseptal leve, de predominio en lóbulos superiores. No se observa derrame pleural. Pericardio fino, sin alteraciones. Corazón de tamaño normal. Calcificaciones coronarias. Grandes vasos mediastínicos de calibre normal. Extensas placas ateromatosas parcialmente calcificadas de la aorta y vasos supraaórticos. Adenopatías subcarinales e hiliares izquierdas de hasta 12 mm de diámetro menor. Espondilosis dorsal. Esqueleto torácico sin lesiones aspecto agresivo. Hernia hiatal.
Impresión diagnóstica: Leve neumomediastino en torno al tercio distal de la pared esofágica y aumento densidad de partes blandas adyacentes, lo que puede estar en contexto de perforación conocida. Moderado enfisema pulmonar. Ateromatosis aórtica, coronaria y de vasos supraaórticos. Bronquiectasias y cambios inflamatorios de la vía aérea. Las tenues opacidades en vidrio esmerilado en lóbulo superior derecho y língula, pudieran ser de origen inflamatorio infeccioso.